Tomografía computada de tórax
Hallazgos: Árbol traqueo-bronquial principal permeable. Persiste atelectasia parcial, asociada a bronquiolectasias, opacidades lineales y algunas calcificaciones, de aspecto cicatricial del lóbulo superior derecho. También se observa en menor cuantía atelectasias parciales en el segmento medial del lóbulo medio y en língula, sin cambios respecto a examen previo. Moderado enfisema centrolobulillar y paraseptal bilateral, con bulas de hasta 23 mm (imagen 64, serie 1). Persisten focos de disminución de atenuación y de vascularización pulmonar, de predominio en língula, sin cambios significativos. Nódulo pulmonar en vidrio esmerilado de 5 mm, en el lóbulo superior derecho (imagen 96, serie 1), que permanece estable en tamaño desde TC del 06/10/2011). No han aparecido nódulos de aspecto sospechosos. Múltiples nódulos calcificados, bilaterales, con aspecto de granulomas, el de mayor tamaño mide 9 mm en el segmento anterior del lóbulo superior izquierdo. No se observa imágenes de condensación. Superficies pleurales sin alteraciones, sin derrame. Pericardio fino. Corazón de tamaño normal. Grandes vasos mediastínicos de trayecto y calibre conservados. Ateromatosis cálcica aorto-coronaria y de los vasos supraaórticos. No se observa linfonodos mediastínicos aumentados de tamaño. Esqueleto torácico sin lesiones traumáticas ni infiltrativas.
Impresión: Nódulo pulmonar derecho, estable en tamaño. Moderado enfisema pulmonar. Atelectasia parcial del LSD, cambios de aspecto secuelar post TBC y signos de bronquiolitis constrictiva, sin variaciones. Ateromatosis aorto-coronaria y de los vasos supraaórticos.